Hallazgos:
Árbol traqueo bronquial principal permeable. Pulmones sin imágenes de condensación ni nódulos sospechosos. Nódulo poligonal paracisural izquierdo de 6 mm, con aspecto de linfonodo intrapulmonar (imagen 166). Enfisema pulmonar centrolobulillar aislado. Superficies pleurales y pericardio sin alteraciones. Corazón de tamaño normal. Pequeña placa calcificada coronaria. Grandes vasos mediastínicos de trayecto y calibre normales. No se observan linfonodos mediastínicos aumentados de tamaño. Esqueleto torácico sin lesiones traumáticas ni destructivas.

Impresión diagnóstica:
Enfisema pulmonar aislado. Ateromatosis coronaria.